Hallazgos:
Vía aérea central permeable. Parénquima pulmonar escasamente insuflado, sin apreciar imágenes de condensación, ni signos de compromiso pulmonar intersticial. Corazón y vasos del mediastino de calibre y configuración normales. No observo adenopatías hiliares, mediastínicas ni supraclaviculares. Superficies pleurales, pericardio sin alteraciones. Corazón de tamaño conservado. No se demostró lesión ósea traumática ni destructiva.

Impresión:
Sin hallazgos de significado patológico específico.